Informe de TC de tórax
Hallazgos: Tráquea y bronquios principales permeables. Lobectomía superior derecha, con deformidad secundaria del bronco fuente derecho, además existe atelectasia cicatricial y bronquiectasias de gran parte del lóbulo inferior derecho. En el lóbulo medio 2 lesiones cavitadas a nivel del segmento medial. Presentan significativo adelgazamiento de las paredes visibles en el estudio previo que son actualmente casi imperceptibles. Otro nódulo cavitado, más caudal en este mismo lóbulo han disminuido significativamente de tamaño (20 mm. en estudio previo, 13 mm. en estudio actual). El foco de condensación del lóbulo inferior derecho también ha disminuido significativamente de tamaño, y actualmente corresponde al área de atelectasia cicatricial ya descrita. En el pulmón izquierdo un área de consolidación nodular en el segmento superior del lóbulo inferior, peribronquial ha disminuido de tamaño, desde 27 x 24 a 26 x 13 mm. Otra área de consolidación con una pequeña cavitación central hacia caudal en el segmento basal posterior del lóbulo inferior izquierdo actualmente se ve representada por una opacidad lineal retráctil. El derrame pleural derecho ha disminuido de cantidad, y presenta signos de pleurodesis. Aorta y arteria pulmonar de calibre normales y permeables. Corazón de tamaño normal. Elevación significativa del hemidiafragma derecho. Reservorio de quiomioterapia en pared torácica superior izquierda con extremo distal de catéter en vena cava superior. No observo adenopatías mediastínicas hiliares ni supraclaviculares.
Impresión: Control de neoplasia pulmonar multifocal, que muestra adelgazamiento de las paredes de algunas lesiones cavitadas y significativa disminución de tamaño tanto de los nódulos pulmonares como de las áreas de consolidación en ambos campos. Atelectasia cicatricial del lóbulo inferior derecho. Cambios propios de Pleurodesis a derecha.